Tomografía computada de tórax
Antecedentes clínicos: Observación enfermedad pulmonar difusa. Poliartritis en estudio.
Descripción de hallazgos: Vía aérea principal permeable. No se observan focos de condensación ni nódulos sospechosos. Engrosamientos pleuroparenquimatosos biapicales asociados a bronquiolectasias y pérdida de volumen. Quiste aérea aislado en lóbulo superior izquierdo de 12 mm, inespecífico. No se observan elementos categóricos sugerentes de enfermedad pulmonar difusa. Corazón de tamaño normal. Pericardio fino, sin derrame. No se observa derrame pleural. Pequeños defectos diafragmáticos basales posteriores, no complicados (hernias de Bochdalek). Grandes vasos mediastínicos de calibre y trayecto conservados. Linfonodos mediastínicos y axilares de tamaño normal. Pequeñas lesiones líticas de bordes bien definidos y menores de 5 mm en cuerpos vertebrales de T1 y T2, no caracterizables en este estudio por su pequeño tamaño. Imagen quística aérea en pedículo derecho de T10.
Impresión: Estudio sin evidencia de enfermedad pulmonar difusa. Engrosamiento pleuroparenquimatoso biapical, posiblemente cicatricial. Pequeñas lesiones líticas en cuerpos vertebrales, indeterminadas.